TC de tórax
Hallazgos: Árbol traqueo-bronquial principal permeable. Pulmones adecuadamente insuflados, sin imágenes de condensación. Nódulo calcificado de 4 mm en el segmento superior del lóbulo inferior izquierdo. Superficies pleurales y pericardio sin alteraciones. Trombos de aspecto agudo de las ramas de la arteria pulmonar para los segmentos basales anterior y posterior del LID, y de la arteria para los segmentos basales del LII. Diámetro del tronco de la arteria pulmonar mide 16 mm. Relación VD/VI menor a 1. Corazón de tamaño normal. Grandes vasos mediastínicos de trayecto y calibre normales. No se observan linfonodos mediastínicos aumentados de tamaño. Esqueleto torácico sin lesiones traumáticas ni infiltrativas evidentes.
Impresión: Tromboembolismo pulmonar agudo, sin signos de sobrecarga del VD. Nódulo pulmonar calcificado en el LII de aspecto benigno.